Descripción de hallazgos:
Tráquea y bronquios principales permeables, de calibre y trayecto conservado. Grandes vasos cervicales de calibre y trayecto normales. La aorta ascendente mide 31 mm, la aorta descendente mide 30 mm. El tronco de la arteria pulmonar mide 30 mm. No se observan linfonodos aumentados de tamaño en mediastino. Corazón de tamaño en límite normal superior. Placas pleurales calcificadas bilaterales, mayor a derecha y en ambas superficies diafragmáticas. En lóbulo inferior izquierdo existe un pequeño foco de relleno alveolar basal posterior con algunas áreas de vidrio esmerilado en este mismo lóbulo y que persisten en cortes en prono. No se observan nódulos pulmonares. Ateromatosis cálcica de aorta y arterias coronarias.

Impresión:
Condensación del lóbulo inferior izquierdo que persiste en cortes en prono. Enfermedad pleural relacionada al asbesto. Ateromatosis cálcica de aorta y arterias coronarias.